INFORME DE TC DE TÓRAX
HALLAZGOS: Árbol traqueo-bronquial principal permeable. Leve enfisema pulmonar paraseptal. Persisten algunas imágenes de vidrio esmerilado sin cambios significativos respecto a examen previo. No se observan focos de condensación ni nódulos mayores a 4 mm en el presente estudio. Fenómenos atelectásicos subsegmentarios basales derechos y atelectasia parcial del lóbulo inferior izquierdo. Persiste derrame pleural bilateral, laminar a derecha y leve a izquierda, el que impresiona de leve mayor cuantía que en examen previo. Pericardio sin alteraciones. Corazón de tamaño conservado. En relación a la vena yugular izquierda se identifica defecto de llene central el cual distiende el vaso y se extiende hasta el tronco venoso braquiocefálico ipsilateral. Nódulo hipodenso en la glándula tiroides en lóbulo tiroideo derecho de 5 mm. Sonda enteral con su extremo distal a nivel del cuerpo gástrico. No observo lesiones óseas destructivas ni infiltrativas en este estudio.
IMPRESIÓN DIAGNÓSTICA: Derrame pleural laminar derecho y leve a izquierda, el cual ha aumentado discretamente respecto a examen previo. Trombosis aguda de la vena yugular interna izquierda, según lo descrito Nódulo tiroideo derecho.